HALLAZGOS:
Vía aérea principal permeable. Pulmones adecuadamente insuflados. Pequeños y múltiples focos de vidrio esmerilado mal delimitados en todo los lóbulos pulmonares, de predominio periférico, en lóbulo medio y lóbulo inferior derecho lóbulo superior. No se identifican nódulos sospechosos. Superficies pleurales lisas, no se identifica derrame pleural ni neumotórax. Corazón de tamaño normal. No se identifica derrame pericárdico significativo. Grandes vasos mediastínicos de trayecto y calibre normales. No se observan linfonodos mediastínicos aumentados de tamaño. No se identifica lesiones óseas traumáticas ni destructivas en el esqueleto torácico.

IMPRESIÓN DIAGNÓSTICA:
Múltiples focos de vidrio esmerilado que impresionan corresponder a focos de relleno alveolar , dentro del diagnóstico diferencial se encuentra patología inflamatorio - Infecciosa y la hemorragia alveolar, correlacionar con antecedentes clínicos.